TC de tórax

Hallazgos:
Árbol traqueo bronquial principal de calibre conservado y permeable. No se observan imágenes de condensación. Nódulo de 2 mm calcificado en el segmento superior del lóbulo inferior derecho. Nódulo de 3 mm también en el segmento superior del lóbulo inferior derecho. Nódulo de 3 mm adyacente a la pleura parietal en el segmento posterior del lóbulo superior derecho. Nódulo de 2 mm en el segmento anterior del lóbulo superior derecho. Nódulo de 6 mm en el segmento ápico posterior del lóbulo superior izquierdo. No se observa derrame pleural ni neumotórax. Aorta torácica, tronco de arteria pulmonar y troncos arteriales supraaórticos de calibre normal y permeable. Pequeñas calcificaciones parietales aórticas. Corazón de tamaño normal sin derrame pericárdico. No se identifican adenopatías mediastínicas.

Impresión:
Nódulos pulmonares bilaterales de naturaleza indeterminada, se sugiere controlar con TAC no contrastada en 6 meses. Nódulo calcificado en el segmento superior del lóbulo inferior derecho de aspecto benigno.